Tomografía computada de tórax
Hallazgos: Examen técnicamente adecuado, con buena opacificación de la arteria pulmonar y sus ramas. No se observan defectos de llene en el árbol arterial pulmonar compatibles con trombos. Tronco de la arteria pulmonar de 30 mm de diámetro. Restantes grandes vasos mediastínicos sin alteraciones evidentes. Corazón aumentado de tamaño, a expensa de cavidades izquierdas, con relación VD/VI < 1. Adenopatía subaórtica de 10 mm. Superficies pleurales y pericardio sin alteraciones. No se observa derrame pleural. Árbol traqueo-bronquial principal permeable. No se observan imágenes de condensación ni nódulos sospechosos. Atelectasias subsegmentarias en los segmentos inferior de la língula y basal anteromedial del lóbulo inferior izquierdo Esqueleto torácico sin lesiones de aspecto agresivo.
Impresión: Examen sin evidencias de tromboembolismo pulmonar. Leve dilatación del tronco arteria pulmonar. Cardiomegalia, a expensa de cavidades izquierdas.